Informe de TC de tórax
Hallazgos: Tráquea y bronquios principal bifurcación de calibre normal, permeables. No se observan imágenes de condensación. No se han agregado nódulos pulmonares sospechosos. Pequeña opacidad nodular de morfología triangular en segmento superior de lóbulo inferior derecho (imagen 137), que impresiona corresponder un linfonodo intrapulmonar y no muestra cambios. No se observa derrame pleural. Pericardio fino. Corazón de tamaño normal. Grandes vasos mediastínicos de calibre y trayecto normales. Escasas placas ateromatosas calcificadas en aorta. Ateromatosis de vasos supraaórticos, con placa mixta en arteria subclavia izquierda que determina una estenosis de al menos un 50% del lumen vascular. Reservorio quimioterapia región pectoral izquierda, con catéter con extremo distal en vena cava superior. No se han agregado adenopatías mediastínicas ni axilares. Persisten linfonodos periesofágicos de hasta 4 mm, sin cambios. Esqueleto torácico sin lesiones infiltrativas evidentes. Engrosamiento parietal esofagogástrico y de la curvatura menor gástrica acorde con antecedentes clínicos. Sonda enteral avanzada abdomen.
Impresión: Examen sin evidencia compromiso metastásico al tórax por su enfermedad base. Ateromatosis aórtica y de vasos supraaórticos, con placa ateromatosa mixta en arteria subclavia izquierda según lo descrito.